Tomografía computada de tórax

Hallazgos:
Árbol traqueo bronquial principal permeable. Pulmones adecuadamente insuflados, sin imágenes de condensación. Se identifican dos nódulos pulmonares de 4 y 3 mm en el segmento basal lateral del lóbulo inferior derecho (imagen 73, imagen 83). Superficies pleurales y pericardio sin alteraciones. Corazón de tamaño normal. Grandes vasos mediastínicos de trayecto y calibre normales. No se observan linfonodos mediastínicos aumentadnos de tamaño. Esqueleto torácico sin lesiones traumáticas ni infiltrativas evidentes. Cambios degenerativos a nivel de la columna dorsal. Incidentalmente se identifica aumento de tamaño de la glándula tiroides a expensas del lóbulo derecho, en el cual se identifica una imagen nodular hipodensa de 4 mm.

Impresión:
Nódulos pulmonares derechos de naturaleza indeterminada. Aumento difuso de tamaño del lóbulo tiroideo derecho asociado a pequeña imagen nodular hipodensa, se sugiere estudiar en forma dirigida.